TC DE TÓRAX

DESCRIPCIÓN DE HALLAZGOS:
Árbol traqueo-bronquial principal permeable. Tubo endotraqueal con extremo distal a 50 mm de la carina. Atelectasias total de los segmentos basales del LID y subsegmentarias del lóbulo inferior izquierdo. Nódulo sólido de 5 mm en el segmento apical del lóbulo superior derecho (imagen 92), sin cambios. Nódulos calcificados en el lóbulo superior derecho y basal izquierdo, benignos. Derrame pleural bilateral de mayor cuantía que en estudio previo, moderado a derecha y leve a izquierda. Corazón de tamaño normal. Calcificaciones coronarias. Leve cantidad de líquido pericárdico, sin cambios. Grandes vasos mediastínicos de trayecto y calibre normales. Ateromatosis parcialmente calcificada aórtica y de vasos supraaórticos. Catéteres venosos yugular derecho, subclavio izquierdo y yugular izquierdo de doble lumen con extremos distales en vena cava superior, el yugular derecho rodeado por una imagen hipodensa con aspecto de trombo. Adenopatías diafragmáticas anteriores derechas de hasta 7 mm. No se observan otros linfonodos mediastínicos, hiliares ni axilares aumentados de tamaño. Sonda enteral con extremo distal gástrico. Esqueleto torácico sin lesiones infiltrativas ni traumáticas. Nódulo tiroideo derecho de 18 mm.

IMPRESIÓN DIAGNÓSTICA:
Aumento del derrame pleural bilateral. Pequeño trombo asociado a catéter yugular derecho. Resto sin cambios.